Tomografía computada de tórax

Descripción de hallazgos:
Traquea y bronquios principales permeables. Aorta torácica de calibre normal, con placas ateromatosas parietales y en troncos supraaorticos, destacando placa hipodensa de superficie irregular en el arco y aorta descendente. Arteria pulmonar de calibre normal y permeable. No se observa linfonodos mediastínicos aumentados de tamaño. Corazón de tamaño normal, sin alteraciones pericárdicas. No se observa derrame pleural. No se evidencia nuevos nódulos pulmonares, persisten los múltiples nódulos cisurales tanto en cisura mayor como menor a derecha en similar número y tamaño que en estudio previo, en particular los dos nódulos de la cisura menor (imagen) y el nódulo de la cisura mayor (imagen), permanecen estables y miden 4 -5 mm. Persisten lesiones óseas escleróticas múltiples vertebrales, escapulares y claviculares, similares a estudio previo.

Impresión:
Control de neoplasia de próstata sin variaciones significativas respecto a examen previo. Múltiples nódulos pericisurales a derecha y lesiones escleróticas óseas sin cambios. Placa ateromatosa de alto riesgo en el arco aórtico, estable. INFORME PACIENTE PROTOCOLO SEGÚN RECIST LESIONES TARGET No Hay. LESIONES NO TARGET Nº Órgano Subsitio 1 nodulos cisurales pulmon derecho Presentes 2 lesiones escleroticas huesos Presentes LESIONES NUEVAS No hay.